TC de tórax
Descripción de hallazgos: Vía aérea principal permeable. No se observa focos de condensación. Ya no son evidentes los pequeños nódulos en lóbulos superiores descritos en examen previo. Los restantes nódulos bilaterales no presentan variación en número ni en tamaño. No han aparecido nuevos nódulos. Superficie pleural y pericardio sin alteraciones. Corazón de tamaño normal. Calcificaciones coronarias. Grandes vasos mediastínicos de calibre normal. Ateromatosis cálcica aórtica. Linfonodos mediastínicos de tamaño normal. Pequeña hernia diafragmática posterior izquierda con contenido adiposo, sin cambios. Esqueleto torácico sin lesiones destructivas.
Impresión diagnóstica: Desaparición de dos nódulos en lóbulos superiores. Resto de los nódulos sin cambios significativos. Ateromatosis aorto-coronaria.